Informe de TC de tórax
Hallazgos: Tráquea y bronquios centrales permeables. Secreciones en bronquio fuente derecho que se movilizan tras maniobra tusiva. Leve enfisema pulmonar de predominio en lóbulos superiores. No se visualiza nódulos pulmonares sospechosos, bandas atelectásicas bibasales. Nódulo sólido bien delimitado de 4 mm. en segmento medial del lóbulo medio. En el mediastino no se observa remanente tímico, ni masas mediastínicas. No hay adenopatías mediastínicas, axilares, hiliares ni supraclaviculares. Aorta torácica de calibre normal con extensa calcificación de arco, segmento descendente, y arterias coronarias. Corazón de tamaño normal. Pericardio fino y sin calcificaciones. En cortes abdominales se observa una lesión exofítica del riñón derecho que impresiona corresponder a quiste y calcificación parietal de la aorta abdominal. Suprarrenales normales.
Impresión diagnóstica: Examen sin evidencias de timoma ni hiperplasia tímica. Leve enfisema. Nódulo indeterminado del lóbulo medio. Quiste renal derecho. Ateromatosis aorto coronaria.